Hallazgos: Árbol tráqueo-bronquial principal permeable. Grandes vasos mediastínicos de trayecto y calibre normal. Tronco de la arteria pulmonar mide 29 mm de diámetro. Pulmones bien insuflados, sin sombras de condensación. Persiste nódulo en el lóbulo medio actualmente de menor tamaño, mide 3 mm. No se identifican otras imágenes nodulares. No se observa derrame pleural ni neumotórax. No se observa linfonodos mediastínicos aumentados de tamaño. Corazón de tamaño normal. Leve derrame pericárdico, sin cambio respecto a estudio previo.
Impresión diagnóstica: Nódulo pulmonar derecho de menor tamaño que estudio anterior. Derrame pericárdico laminar, sin cambios.